HALLAZGOS: Vía aérea principal permeable. Persisten sin variaciones significativas los quistes, las bronquiectasias, el vidrio esmerilado y las áreas de mosaico descritos en el examen previo. Los nódulos calcificados bilaterales y los nódulos intraquísticos no calcificados no presentan cambios. No han aparecido nuevas alteraciones parenquimatosas pulmonares. Superficie pleural y pericardio sin alteraciones. Corazón y grandes vasos mediastínicos sin alteraciones. Ateromatosis calcificada aórtica. Linfonodos mediastínicos de tamaño conservado. Catéter de quimioterapia con reservorio en el hemitórax superior izquierdo con extremo distal en vena cava superior sin cambios de posición. Resto del estudio sin variaciones significativas.
IMPRESIÓN DIAGNÓSTICA: Estabilidad de la enfermedad pulmonar difusa con nódulos y quistes. Resto sin cambios significativos.